TC de tórax

Descripción de hallazgos:
Traque y bronquios principales permeables y de calibre normal Corazón de tamaño conservado sin derrame pericardio. Adenopatías paratraqueales izquierdas e hiliares bilaterales de redominio derecho. Vasos mediastínicos de calibre normal y permeables. Campo pulmonar derecho bien expandido sin imagenEs de condensación ni nódulos. Severa atelectasia de la lingula y lóbulo inferior izquierdo en relación a severo derrame pleural ipsilateral con engrosamientos focales y puntiformes de la pleural visceral especialmente hacia lóbulo superior. El lóbulo superior izquierdo no presenta imágenes de condensación ni nódulos. Se observan algunas adenopatías en el ligamento gastrohepatico.